TC de tórax
Hallazgos: Tráquea y árbol bronquial principal permeable. Mínima dilatación bronquial bibasal, en lóbulo medio y segmento anterior del lóbulo superior derecho. Foco de condensación periférico en el segmento basal lateral del lóbulo inferior derecho. Opacidades en vidrio esmerilado peribroncovasculares en el lóbulo superior derecho, lóbulo medio y lóbulo inferior izquierdo, algunas de morfología nodular. Nódulo sólido de 8 por 12 mm en el segmento basal lateral del lóbulo inferior derecho (223), de morfología alargada y bordes bien definidos. No se observa derrame pleural. Corazón de tamaño normal. No se observa derrame pericárdico. Calcificaciones en arterias coronarias. Grandes vasos mediastínicos de trayecto y calibre normal. Ateromatosis calcificada de la aorta, vasos supra-aórticos y aorta descendente. No se observa linfonodos mediastínicos aumentados de tamaño. Sin lesiones óseas de carácter agresivo. Leve acuñamiento de la plataforma superior del cuerpo vertebral T5. Hernia hiatal por deslizamiento. Calcificaciones puntiformes en las glándulas suprarrenales.
Impresión diagnóstica: Foco de condensación en el lóbulo inferior derecho y focos de vidrio esmerilado bilaterales, posiblemente de origen inflamatorio - infeccioso. Algunas bronquiectasias bilaterales. Nódulo pulmonar del lóbulo inferior derecho, de naturaleza indeterminad, pudiera corresponder a linfonodo intrapulmonar. Ateromatosis aortocoronaria. Hernia hiatal.